HALLAZGOS: Árbol traqueo bronquial principal permeable. Pulmones adecuadamente insuflados. Nódulo pulmonar sólido que compromete el segmento anterior del LSD y el lóbulo medio, mide 23mm en su eje mayor, presenta contornos lobulados, bordes espiculados. Nódulo pulmonar solido en segmento basal posterior del LID que mide 14 mm en su eje mayor, corona banda parenquimatosa adyacente, y múltiples opacidades agrupadas en árbol en brote en dicho segmento. No se observan otros nódulos sospechosos. Moderado enfisema centrolobulillar homogéneo. Superficie pleural y pericárdica de aspecto normal, salvo retracciones en relación a nódulos descritos. No se observa derrame pleural ni neumotórax. Grandes vasos mediastínicos de calibre y trayecto normal. Calcificaciones aorticas parietales y en ambas coronarias en su porción proximal proximales con discretas calcificaciones. Corazón de tamaño normal. No se observan linfonodos aumentados de tamaño. Cambios degenerativos en columna dorsal. Resto de esqueleto torácico sin lesiones que sugieran infiltración ni traumatismos. La imagen de abdomen superior muestra nodular la glándula supra renal izquierda, de aproximadamente 9 mm.
IMPRESIÓN: Nódulo de aspecto neoplásico en lóbulo superior derecho, con aparente compromiso transcisural hacia el lóbulo medio. Nódulo del lóbulo inferior derecho, de naturaleza indeterminada, podría corresponder a una lesión inflamatoria si bien no se puede descartar implante. Enfisema moderado. Nódulo suprarrenal izquierdo, de naturaleza indeterminada. Se sugiere complementar con PET CT. Ateromatosis aórtica y coronaria.